Informe de TC de tórax
Descripción de hallazgos: Vía aérea central permeable. Pulmones adecuadamente insuflados, sin imágenes de condensación. No se observa derrame pleural ni neumotórax. Grandes vasos mediastínicos de trayecto y calibre conservado. Cámaras cardíacas de tamaño normal. No se observa linfonodos mediastínicos aumentados de tamaño. Pequeño hemangioma del cuerpo vertebral de L1.
Impresión: Examen sin hallazgos significativos.